Tomografía computada de tórax

Hallazgos:
Árbol traqueo bronquial principal permeable. Escaso enfisema centrolobulillar. No se observan imágenes de condensación. Opacidad mal delimitada en el aspecto inferior de la língula inferior, asociado a opacidades lineales sugerentes de atelectasias subsegmentarias. Algunas opacidades en banda en el lóbulo medio segmento lateral, sugerente de atelectasia subsegmentarias. No se observan nódulos sospechosos. Superficie pleural y pericardio sin alteraciones. Vasos supraaórticos, de calibre conservado, permeable. Tronco de la arteria pulmonar mide 28 mm. Leve aumento del tamaño cardíaco. Marcapaso pectoral izquierdo con electrodos en ventrículo y aurícula derecha. Placas calcificadas en arco aórtico, válvula aórtica, arterias coronarias. Cambios post quirúrgicos de by-pass coronario. No se observan adenopatías mediastínicas. Tiroides aumentada de tamaño, heterogénea, con nódulos mal definidos bilaterales, el mayor de ellos con algunas calcificaciones de 17 mm de diámetro. Leve ascenso diafragmático derecho. Cambios post quirúrgicos a nivel esternal, con suturas metálicas asociado a falta de consolidación ósea. Fracturas costales derechas consolidadas.

Impresión:
El examen sin hallazgos sugerentes de diseminación de su enfermedad en el tórax. Cardiomegalia leve. Ateromatosis aórtica. Bocio nodular.